TOMOGRAFÍA COMPUTADA DE TÓRAX

HALLAZGOS:
Vía aérea principal permeable. No se observan imágenes de condensación. Escasas imágenes de enfisema centroacinar y paraseptal bilateral. Pequeños nódulos pulmonares bilaterales calcificados, benignos. No se observa derrame pleural ni neumotórax. Tronco de la arteria pulmonar de calibre normal. Aorta permeable. En la región sinusal mide 47 mm y en aorta descendente torácica alcanza un diámetro máximo de 43 mm. Presenta extensas placas de ateroma, algunas parcialmente calcificadas y otras hipodensas de superficie irregular. Corazón de tamaño conservado, con crecimiento de aurícula derecha. Calcificaciones en arterias coronarias. No se observa linfonodos mediastínicos mayores de 10 mm.

IMPRESIÓN DIAGNÓSTICA:
Enfisema pulmonar. Extensa ateromatosis cálcica aórtica con placas de superficie vulnerable. Dilatación de la raíz aórtica (sinusal) y aorta descendente torácica. Ateromatosis de arterias coronarias.